Hallazgos: Árbol traqueo-bronquial principal permeable. Algunas impactaciones mucosas en la vía aérea distal de los lóbulos inferiores. Pulmones adecuadamente insuflados, sin imágenes de condensación ni nódulos sospechosos. Pequeño nódulo paracisural derecho ovalado de 4 mm, en relación a cisura mayor, con aspecto de linfonodo intrapulmonar. Superficies pleurales y pericardio sin alteraciones. Corazón de tamaño normal. Grandes vasos mediastínicos de trayecto y calibre normales. No se observa linfonodos mediastínicos aumentados de tamaño. Esqueleto torácico sin lesiones de aspecto agresivo.
Impresión: Sin hallazgos de significado patológico.